TC DE TÓRAX
HALLAZGOS: Vía aérea central permeable. Opacidades en vidrio esmerilado en el segmento posterior y nodulares centrolobulillares apicales del lóbulo superior derecho. Atelectasia completa del lóbulo inferior derecho, parciales del lóbulo medio y lóbulo inferior izquierdo y subsegmentarias en el resto de los lóbulos pulmonares. Derrame pleural bilateral, de moderada cuantía a derecha y leve a izquierda, sin signos de loculación. Corazón de tamaño normal, sin derrame pericárdico significativo. Grandes vasos mediastínicos de trayecto y calibre normal, permeables. No se identifican adenopatías mediastínicas. Secuela de fractura del quinto arco costal anterior izquierdo. No se observan lesiones óseas de aspecto agresivo.
IMPRESIÓN DIAGNÓSTICA: Nódulos centrolobulillares y opacidades en vidrio esmerilado en el lóbulo superior derecho, de aspecto inflamatorio - infeccioso. Derrame pleural bilateral, moderado a derecha y leve a izquierda. Atelectasia completa del lóbulo inferior derecho y parcial del lóbulo medio e inferior izquierdo.